Informe de TC de tórax
Hallazgos: Arbol tráqueo bronquial principal permeable. Leve derrame pleural izquierdo. Pequeño nódulo no calcificado de 2 cm. en relación a la cisura del lóbulo medio derecho. Aorta con placas parietales ateromatosas calcificadas. Vena cava permeable. Corazón de tamaño normal. No se observa derrame pericárdico. No se observan adenopatías mediastínicas.
Impresión diagnóstica: Pequeño nódulo no calcificado de 2 mm. en relación a la cisura del lóbulo medio, de aspecto indeterminado. Se sugiere controlar. Leve derrame pleural izquierdo. Ateromatosis cálcica aórtica.